HALLAZGOS:
Vía aérea principal permeable, con algunas secreciones en la tráquea. Bronquiectasias cilíndricas escasas en el lóbulo inferior izquierdo. No se observa focos de condensación ni nódulos pulmonares sospechosos. Fino retículo periférico pulmonar bilateral de predominio en lóbulos inferiores. No se observa panal. Bandas atelectásicas basales derechas. No se observa derrame pleural. Grandes vasos del mediastino de calibre conservado. Placas de ateroma calcificadas parietales aórticas y en vasos supraaórticos. Corazón de tamaño normal. Leve cantidad de líquido pericárdico. No se observa adenopatías mediastínicas. Esqueleto torácico sin lesiones destructivas. Pequeños nódulos hipodensos tiroideos bilaterales. Calcificaciones puntiformes en los senos renales.

IMPRESIÓN:
Signos de enfermedad pulmonar intersticial leve. Bronquiectasias en lóbulo inferior izquierdo. Ateromatosis aórtica. Microlitiasis renal bilateral.